Descripción de hallazgos: Vía aérea central permeable. No se observa focos de condensación. Suturas pulmonares, finas opacidades en vidrio esmerilado parcheadas y bandas atelectásicas en el lóbulo inferior izquierdo, en contexto de cambios postquirúrgicos. Secreciones bronquiales en la región superior del lóbulo inferior izquierdo y pequeños nódulos centrolobulillares. Opacidades reticulares, asociado a bandas atelectásicas en la língula, de menor magnitud respecto de estudio previo. Superficies pleurales y pericardio sin alteraciones. Corazón de tamaño normal. Arteria pulmonar de calibre normal, mide 23 mm. Aorta de trayecto y calibre normal. No se observan linfonodos mediastínicos aumentados de tamaño. Esqueleto torácico sin lesiones destructivas evidentes.
Impresión diagnóstica: Cambios quirúrgicos basales izquierdos. Secreciones endobronquiales y nódulos centrolobulillares focales del segmento superior del lóbulo inferior izquierdo, que puede corresponder a impactación mucosa o cambios inflamatorios de la vía aérea distal (bronquiolitis). Resto sin cambios.